Hallazgos: Respecto a examen previo, persisten los dos tubos de drenaje ubicados en la región retrofaríngea y el otro con extremo distal en el aspecto posterior del bronquio fuente izquierdo, no identificándose colecciones mediastínicas. Linfonodos mediastínicos aumentados de tamaño, midiendo hasta 13 mm de diámetro. Árbol traqueobronquial principal permeable. Derrame pleural bilateral de carácter moderado mayor a derecha, de mayor cuantía que en examen previo y que determina condensaciones atelectásicas de los segmentos basales de ambos lóbulos inferiores. Corazón de tamaño normal en límite alto. No se identifica derrame pericárdico. Imagen hipodensa en aurícula izquierda compatible con trombo que impresiona levemente aumentado de tamaño respecto a examen previo. Aorta permeable con múltiples calcificaciones parietales. Calcificaciones en arterias coronarias, plano valvular aórtico y del anillo de la válvula mitral. Incidentalmente se observa imagen hipodensa en el parénquima esplénico, no visible en forma evidente en examen previo, compatible con infarto a este nivel.
Impresión: Control de perforación esofágica, sin evidencias de colecciones mediastínicas en la actualidad. Derrame pleural bilateral de carácter moderado, de mayor cuantía que en examen previo. Trombo en aurícula izquierda, levemente aumentado de tamaño respecto a examen previo. Adenopatías mediastínicas. Ateromatosis cálcica de la aorta. Infarto esplénico.